TC DE TÓRAX
HALLAZGOS: Árbol traqueo-bronquial principal permeable. Secreciones traqueales. Enfisema paraseptal leve. Nódulos pulmonares de 6 mm en el segmento anterior del lóbulo superior derecho (imagen 45), 3 mm en el segmento anterior de lóbulo superior derecho (imagen 56) y de 4 mm en el segmento superior del lóbulo inferior derecho (imagen 70). Opacidad focal mal delimitada en el segmento basal posterior del LID, inespecífica. Superficies pleurales y pericardio sin alteraciones. Corazón de tamaño normal. Grandes vasos mediastínicos de trayecto y calibre normales. Ateromatosis aórtica y de arterias coronarias. No se observan linfonodos mediastínicos aumentados de tamaño. Esqueleto torácico con cambios degenerativos, sin lesiones traumáticas ni infiltrativas evidentes. Pequeñas imágenes hipodensas tiroides bilaterales. En imágenes de abdomen superior se observa un quiste renal izquierdo de 14 mm.
IMPRESIÓN DIAGNÓSTICA: Enfisema pulmonar leve. Nódulos pulmonares derechos de naturaleza indeterminada. Ateromatosis aórtica y de arterias coronarias. Quiste renal izquierdo.